TC de tórax

Descripción de hallazgos:
Vía aérea principal permeable. Opacidad nodular en el segmento apical del lóbulo superior derecho sin cambios. Pequeño nódulo de 3 mm en el segmento medial del lóbulo medio estable en tamaño. Han aparecido pequeñas imágenes nodulares y opacidades parenquimatosas, de distribución peribroncovascular en el lóbulo inferior derecho y una tenue opacidad en vidrio esmerilado en la periferia del segmento superior del lóbulo inferior izquierdo. No se observa derrame pleural ni neumotórax. Grandes vasos mediastínicos de trayecto y calibre conservados. Corazón de tamaño normal. Leve cantidad de líquido pericárdico. Linfonodo retrocrural derecho hipodenso que mide 19 mm en su eje menor (previamente medía 21 mm). Linfonodos paraaórticos levemente aumentados de tamaño, el mayor a izquierda de centro hipodenso de 8 mm (previamente medía 12 mm).

Impresión:
Adenopatías paraaórticas y retrocrural derecha de centro hipodenso de leve menor tamaño que en examen previo. Opacidades parenquimatosas en los lóbulos inferiores de reciente aparición, posiblemente inflamatorias. Pequeños nódulos pulmonares derechos estables en tamaño.